TC de tórax
Hallazgos: Vía aérea principal permeable. Pulmones sin focos de condensación ni nódulos de aspecto sospechoso. No se observa derrame pleural ni pericárdico. Corazón de tamaño normal. Calcificaciones valvulares aórticas. Grandes vasos del mediastino de calibre normal, permeables. Ateromatosis aortocoronaria. No se identifican adenopatías mediastínicas. Fracturas consolidadas de los arcos posteriores de las costillas 7ª a 10ª izquierdas.
Impresión diagnóstica: Ateromatosis aorto coronaria.